HALLAZGOS: Tráquea y bronquios principales permeables. Nódulo de 3 mm en lóbulo superior izquierdo (imagen 93). Nódulo de 5 mm en lóbulo superior derecho (imagen 104. Nódulo de 6 mm en lóbulo superior izquierdo (imagen 133). Estos nódulos descritos no eran evidentes en estudio previo, y en el contexto sugieren implantes. Tenue opacidad de la língula no ha variado. Pleura y pericardio sin alteraciones. Corazón de tamaño normal. Disminución de calibre de la vena innominada, sin cambios. Resto de grandes vasos mediastínicos de calibre y trayecto normales. Catéter venoso central subclavio izquierdo con reservorio en hemitórax superior izquierdo y extremo distal en vena cava superior. No se identifica linfonodos mediastínicos e hiliares mayores a 10 mm. No se observan lesiones óseas destructivas. Hernia de Bochdalek izquierda con contenido adiposo, sin cambios.
IMPRESIÓN DIAGNÓSTICA: Nódulos pulmonares (3) sugerente de implante.